Informe de TC de tórax
Hallazgos: Arbol tráqueo bronquial principal permeable. No se observan imágenes de condensación. En el segmento basal lateral del lóbulo inferior izquierdo se identifica un nódulo de 4 mm., estable (Imagen 87). Pleura y pericardio sin alteraciones. Corazón de tamaño aumentado. Grandes vasos mediastínicos de trayecto y calibre conservados. El tronco de la arteria pulmonar mide 26 mm. y la aorta ascendente mide 34 mm. Placas ateromatosas de los vasos supraaórticos, Aorta y vasos coronarios, algunas de ellas calcificadas. Linfonodos calcificados paratraqueales derechos, reflejando enfermedad granulomatosa previa. No se observan lesiones óseas destructivas
Impresión diagnóstica: Nódulo basal izquierdo de aspecto benigno, estable respecto a examen previo. Ateromatosis aórtica, de vasos supraaórticos y vasos coronarios.